TOMOGRAFÍA COMPUTADA DE TÓRAX

HALLAZGOS:
Moderado a severo neumotórax izquierdo, con atelectasia completa del lóbulo inferior izquierdo y algunas bandas en lóbulo superior izquierdo. Árbol tráqueo-bronquial principal permeable, con algunas secreciones mucosas en bronquio fuente y para el lóbulo superior derechos e imágenes de impactación mucosa en el lóbulo superior izquierdo. No se observan imágenes de condensación ni nódulos sospechosos en el parénquima expandido. Pequeño nódulo calcificado derecho de 2 mm. Pequeños focos de opacidad en vidrio esmerilado en segmento medial del lóbulo medio. Escasos quistes aéreos de aspecto enfisematoso. Derrame pleural laminar izquierdo. A derecha no se observa derrame pleural. Pericardio sin alteraciones. Grandes vasos mediastínicos de trayecto y calibre normal. Algunas placas ateromatosas calcificadas en el arco aórtico y aorta descendente. Corazón de tamaño normal. Calcificaciones en vasos coronarios. No se observa linfonodos mediastínicos aumentados de tamaño. Fractura lineal del arco anterior de la 2º costilla izquierda, asociado a pequeño hematoma subperióstico y enfisema de partes blandas adyacentes. Primeros arcos costales bilaterales de aspecto hipoplásico, parcialmente fusionados con el arco subyacente. Cambios degenerativos de la columna dorsal.

IMPRESIÓN:
Moderado a severo neumotórax izquierdo y derrame pleural laminar ipsilateral. Fractura costal izquierda, asociada a leve enfisema de partes blandas adyacentes. Focos de opacidad en vidrio esmerilado del lóbulo medio de posible origen inflamatorio infeccioso. Trazas de enfisema pulmonar. Ateromatosis cálcica aórtica y coronaria.